Descripción de hallazgos: Adecuado contraste en la arteria pulmonar y en sus ramas principales. No se identifica defecto de llene sugerentes de trombos. El tronco de la arteria pulmonar de calibre normal, mide 24 mm. La relación ventrículo derecho / ventrículo izquierdo es menor 1. Aorta de trayecto y calibre normales, con algunas placas de ateromas calcificadas parietales. Tráquea y bronquios permeables. No se observa focos de consolidación, neumotórax ni derrame pleural. No se observa linfonodos mediastínicos aumentados de tamaño.
Impresión: Examen negativo para tromboembolismo pulmonar. Ateromatosis cálcica aórtica.